TC de tórax
Descripción de hallazgos: Vía aérea principal permeable. No se observa focos de condensación ni nódulos sospechosos. Atelectasia subsegmentaria basal derecha . Superficies pleurales y pericardio sin alteraciones. Grandes vasos mediastínicos de trayecto y calibre normales. El tronco de la arteria pulmonar mide aproximadamente 28 mm. Ateromatosis cálcica de la aorta, raíz de los vasos supraaórticos y arterias coronarias. No se observan adenopatías mediastínicas. Esqueleto óseo visualizado sin evidencia de lesiones traumáticas ni destructivas.
Impresión diagnóstica: Examen sin evidencia de diseminación intratorácica de primario conocido. Ateromatosis aórtica aorto-coronaria.